TC de tórax
Hallazgos: La aorta torácica presenta calibre normal (35 mm en segmento ascendente y 27 mm en segmento descendente). Hay calcificación leve en la aorta a nivel del arco, sin comprometer la cara anterior de la aorta descendente craneal. Mínima calcificación de los velos de la válvula aórtica. Moderada calcificación de los tres vasos coronarios. Pericardio fino, sin derrame ni calcificaciones. No observo contacto directo de estructuras cardiovasculares mayores con la pared posterior del esternón. Mínimo derrame pleural bilateral. Atelectasia subsegmentaria bibasales. Escasas opacidades de relleno alveolar periféricas en ambos lóbulos superiores.